Descripción de hallazgos:
Árbol traqueo-bronquial principal permeable. Pulmones adecuadamente insuflados, sin imágenes de condensación. Nódulo pulmonar en la lingula, de 3.5 mm (imagen 74/155). Bandas atelectasicas subsegmentarias bibasales. Superficies pleurales y pericardio sin alteraciones. Corazón de tamaño aumentado, con relación VD/VI >1.Reflujo a venas suprahepáticas. No se observa defectos de llene en el árbol arterial pulmonar compatibles con trombos. Tronco de la arteria pulmonar de 41 mm de diámetro, con prominencia de las ramas principales, especialmente de la derecha. Grandes vasos mediastínicos de disposición normal. No se observan linfonodos mediastínicos aumentados de tamaño.

Impresión:
Signos tomográficos de hipertensión pulmonar Cardiomegalia Nódulo pulmonar izquierdo, de naturaleza indeterminada.